Hallazgos:
Árbol tráqueo bronquial principal permeable. En el aspecto posterior del bronquio fuente izquierdo se observa una pequeña saliente de perfil, sin una clara continuidad con el esófago. No se observa imágenes de condensación ni nódulos. Pequeño neumotórax ápico medial izquierdo tabicado de aspecto residual. Superficies pleurales y pericardio sin alteraciones- Corazón de tamaño normal. Grandes vasos mediastínicos de trayecto y calibre normal. No se observa linfonodos mediastínicos aumentados de tamaño. Esqueleto torácico sin lesiones infiltrativas con un nódulo de Schmörl en cuerpo vertebral D5.

Impresión diagnóstica:
Pequeño divertículo en el aspecto posterior del bronquio fuente izquierdo, sin continuidad evidente con el esófago. Pequeño neumotórax izquierdo, de aspecto residual.